Tomografía computada de tórax

Hallazgos:
Árbol tráqueo-bronquial principal permeable. Algunas imágenes de impactación mucosa en el segmento apical del lóbulo superior derecho y lingular. Disminución de volumen del lóbulo inferior izquierdo. No se observan imágenes de condensación ni nódulos sospechosos. Atelectasias subsegmentarias basales izquierdas, de lóbulo medio y língula. Trazas de enfisema centrilobulillar. Superficies pleurales y pericardio sin alteraciones. No se observa derrame pleural. Grandes vasos mediastínicos de trayecto y calibre normal. El tronco de la arteria pulmonar mide 28 mm. Ateromatosis mixta predominantemente hipodensa aórtica y los vasos supraaórticos. Placas de ateroma parcialmente calcificada en el origen de la arteria subclavia izquierda que determina una estenosis moderada. Algunas placas ateromatosas calcificadas en los vasos coronarios. Corazón de tamaño normal. No se observa linfonodos mediastínicos aumentados de tamaño. No se observan lesiones traumáticas ni destructivas en el esqueleto torácico. Cambios degenerativos de la columna dorsal. Lesión escapular izquierda, ovalada, de bordes escleroticos bien definidos, de 12 mm de diámetro mayor, de aspecto no agresivo. Pequeño nódulo hipodenso tiroideo izquierdo. Gran hernia hiatal.

Impresión diagnóstica:
Examen sin evidencia de diseminación torácica. Trazas de enfisema pulmonar. Ateromatosis aortocoronaria y de los vasos supraaórticos. Estenosis moderada de arteria subclavia izquierda. Hernia hiatal.